Hallazgos:
Reservorio para quimioterapia en región pectoral derecha con extremo distal en vena cava superior. Árbol traqueo bronquial principal permeable. Pulmones adecuadamente insuflados. No se observan focos de consolidación pulmonar, derrame pleural ni neumotórax. No se observan nódulos pulmonares sospechosos. Grandes vasos mediastínicos de calibre y trayecto normal. Superficie pleural y pericárdica sin lesiones. No se observan linfonodos aumentados de tamaño. Cambios degenerativos en columna dorsal. Resto de esqueleto torácico sin lesiones infiltrativas ni traumáticas evidentes.

Impresión diagnóstica:
Examen sin hallazgos sugerentes de diseminación en el tórax.